HALLAZGOS:
Cirugía de revascularización miocárdica. Hallazgos. Vía aérea principal permeable, con engrosamiento bilateral de las paredes bronquiales. Secreciones en el lumen de la tráquea. No se observa focos de condensación ni nódulos pulmonares sospechosos. Atelectasias subsegmentarias bibasales. Derrame pleural laminar izquierdo. Grandes vasos del mediastino de calibre conservado. No se observa calcificaciones en la aorta ascendente tubular. Escasas calcificaciones en troncos supraaórticos. Corazón de tamaño normal. Calcificaciones coronarias y stent en arteria DA. Leve derrame pericárdico. Linfonodos mediastínicos de tamaño normal. Esqueleto torácico sin lesiones infiltrativas.

IMPRESIÓN:
Ateromatosis coronaria y de troncos supraaórticos. Derrame pleural laminar izquierdo y leve derrame pericárdico.